Descripción de hallazgos: Tráquea y bronquios principales permeables. Engrosamiento parietal bronquial y bronquiolar. Focos de vidrio esmerilado peribroncovasculares, condensantes en todos los lóbulos pulmonares, de predominio derecho. Se observan además algunos nódulos centrolobulillares mal definidos y engrosamiento septal. Enfisema paraseptal sustancial, predominio superior con bulas de hasta 18 mm de diámetro. Moderada cantidad de líquido pleural bilateral asociado a Atelectasias/condensaciones bibasales. Escaso derrame pericárdico. Corazón aumentado de tamaño. El tronco de la arteria pulmonar mide 32 mm de diámetro. La aorta presenta un calibre conservado. Ateromatosis calcificada aórtica. Adenopatía paratraqueal superior derecha de 10 mm en el eje menor. No se observan lesiones óseas traumáticas ni destructivas.
Impresión: Focos de condensación multilobares asociados a áreas en vidrio esmerilado, de distribución predominantemente perihiliar. Estos hallazgos son atípicos para neumonía por COVID-19. Considerar origen inflamatorio - infeccioso, versus otras causas de ocupación alveolar dentro del diagnóstico diferencial. Escasos signos de Congestión pulmonar. Enfisema pulmonar. Derrame pleural bilateral de moderada cuantía. Dilatación del tronco pulmonar.